Tomografía computada de tórax

Descripción de hallazgos:
Tráquea y bronquios principales permeables. Pulmones presentan retículo intralobulillar subpleural de predominio medio - basal y posterior bilateral, asociado a bronquiolectasias por tracción algunos quistes y leve panal, sin cambios significativos. En ápices pulmonares se observa engrosamientos pleuroparenquimatosos calcificados que condicionan bronquiectasias. Nódulo calcificado de mayor tamaño mide 10 mm en segmento anterior del lóbulo inferior derecho. Se observa otros nódulos calcificados en el parénquima, previamente descritos, benignos y sin cambios. No se observa derrame pleural ni pericárdico. Calcificación pleural anterior en el lóbulo superior derecho. Linfonodos mediastínicos, algunos calcificados e hiliares derechos, hasta 10 mm. Adenopatías cervicales inferiores izquierdas de hasta 12 mm, presentes en estudio previo. Grandes vasos mediastínicos de trayecto y calibre conservado. Ateromatosis aórtica y coronaria. Leve dilatación de arterias bronquiales hasta 3 mm, desde arco aórtico y aorta descendente proximal. Tiroides pequeña. Esófago dilatado con ascenso de la unión esofagogástrica. Espondilosis dorsal y acentuación de la cifosis torácica.

Impresión:
Hallazgos compatibles con enfermedad pulmonar intersticial fibrosante tipo UIP, estable. Cicatrices apicales bilaterales, Ateromatosis aórtica y de arterias coronarias. Pequeña hernia hiatal. Pequeñas adenopatías cervicales inferiores izquierdas e hiliares derechas, inespecíficas.